Hallazgos:
Examen limitado por adquisición en espiración, buena opacificación de la arteria pulmonar y sus ramas. No se observa defectos de llene en el árbol arterial pulmonar compatibles con trombos. Tronco de la arteria pulmonar de 26 mm de diámetro. Cámaras cardiacas de tamaño conservado, con relación VD/VI < 1. Aorta de calibre conservado, con algunas calcificaciones parietales en la porción descendente. No se observa linfonodos mediastínicos aumentados de tamaño. Superficies pleurales y pericardio sin alteraciones. Árbol traqueo-bronquial principal permeable. Pulmones sin imágenes de condensación ni nódulos sospechosos. Opacidades en vidrio esmerilado en regiones declive, de distribución bilateral y simétrica, de aspecto hipoventilatorio. Quistes pulmonares bilaterales de pared fina bien delimitados, de predominio en los lóbulos inferiores, de distribución más bien periférica. Esqueleto torácico sin lesiones. Quistes parapiélicos renales izquierdos.

Impresión diagnóstica:
Examen sin evidencias de tromboembolismo pulmonar. Enfermedad pulmonar quística bilateral, considerar entre los diagnósticos diferenciales neumonía intersticial linfocítica (LIP).